Informe de TC de tórax
Hallazgos: Se identifica una oclusión del tercio proximal de la arteria subclavia izquierda cercano al ostium, con una extensión de 30 mm, la que se contrasta por ramas de la torácica interna izquierda y ramas musculares cervicales posteriores. La arteria vertebral izquierda nace en conjunto con la vertebral, sin embargo se observa permeable. Aneurisma fusiforme de aorta torácica, de 44 mm de diámetro transverso, parcialmente trombosado. Nace inmediatamente distal al origen de la subclavia y la vertebral izquierda y presenta una extensión de 7.5 cm, finalizando en aorta descendente proximal. Aorta descendente tortuosa, levemente dilatada. Placas de ateroma mixtas en aorta torácica. No se observan defectos de llene sugerentes de trombos a nivel de arteria pulmonar y ramas segmentarias. Arteria pulmonar a nivel de la bifurcación de calibre normal. Cámaras cardiacas de tamaño normal, sin desviación de septo y con relación VD/VI menor a 1. Árbol tráqueo-bronquial principal permeable. Pulmones sin imágenes de condensación ni nódulos. Enfisema centro lobulillar y paraseptal de predominio apical. Imagen cistoidea lingular de 19 m. No se observa derrame pleural. No se observa linfonodos mediastínicos aumentados de tamaño. Tiroides de estructura heterogénea y con nódulos en su espesor.
Impresión diagnóstica: Ateromatosis de aorta torácica. Aneurisma de aorta torácica parcialmente trombosado. Oclusión del tercio proximal de la arteria subclavia izquierda, con recanalización desde ramas cervicales posteriores. Arteria vertebral izquierda permeable con un ostium común con arteria subclavia. Enfisema pulmonar . Nódulos tiroideos.